Tomografía computada de tórax

Hallazgos:
Examen con artefacto de movimiento. Cánula de traqueostomía bien posicionado. Árbol traqueobronquial principal con escasas mucosidades en tráquea. Engrosamiento leve de paredes bronquiales de para el lóbulo medio y segmento basal posterior derecho y língula. No se observan focos de condensación. En segmentos basales posteriores de ambos campos pulmonares se observa atelectasias No se observan nódulos sospechosos. No se observa derrame pleural ni pericárdico. Corazón de tamaño normal. Tronco de arteria pulmonar mide 30 mm, resto de grandes vasos mediastínicos de calibre y trayecto normal. No se observan linfonodos mayores de 10 mm. Esqueleto torácico sin lesiones traumáticas ni destructivas.

Impresión:
Atelectasias bibasales, mayor a derecha. Leve dilatación de tronco principal de arteria pulmonar.